TC de tórax

Descripción de hallazgos:
Árbol traqueo-bronquial principal permeable. No se observan focos de condensación. Pequeño opacidad nodular, con atenuación en vidrio esmerilado, de 4 mm en la periferia del LII (Imagen 192) Banda atelectasia subsegmentaria del LSD y finas bandas atelectásicas bibasales. No se observa derrame pleural. Corazón de tamaño normal. Pericardio sin alteraciones Grandes vasos mediastínicos de trayecto y calibre normales. No se observan linfonodos mediastínicos aumentados de tamaño. Algunos linfonodos calcificados hiliares a derecha, probablemente secuelares. Linfonodos axilares bilaterales, inespecíficos. Esqueleto torácico sin lesiones.

Impresión diagnóstica:
No se demostró focos de condensación ni alteración pulmonar difusa actuales. Pequeño nódulo subsólido del LII, de naturaleza indeterminada.